Tomografía computada de tórax

Hallazgos:
Árbol tráqueo-bronquial principal permeable. Banda parenquimatosa retráctil, con una zona nodular parcialmente calcificada en segmento apical de lóbulo superior derecho, sin cambios. Nódulo subsólido de 7 mm en segmento basal posterior del lóbulo inferior izquierdo (imagen 168), sin variación significativa. Se han resuelto las opacidades centrolobulillares en el lóbulo inferior izquierdo. Leve derrame pleural izquierdo, no visible en estudio previo. No se observa derrame pericárdico. Corazón de tamaño normal. Grandes vasos mediastínicos de trayecto y calibre normales. No se observa linfonodos mediastínicos aumentados de tamaño. Reservorio de quimioterapia en región pectoral izquierda, con extremo distal en vena innominada. Nódulo tiroideo izquierdo de 9 mm sin cambios. Cambios quirúrgicos de esófago - entero anastomosis. Esqueleto torácico sin lesiones traumáticas ni destructivas.

Impresión:
Leve derrame pleural izquierdo, no visible en estudio previo. Resolución de los signos de bronquiolitis en el lóbulo inferior izquierdo. Nódulo pulmonar izquierdo de naturaleza indeterminada, sin cambios Opacidad parenquimatosa de aspecto residual en el lóbulo superior derecho, sin cambios.